HALLAZGOS:
Árbol traqueobronquial principal se observa permeable. Persisten sin cambios los nódulos ubicados en los segmentos basales lateral y anterior del lóbulo inferior derecho, ambos de 2mm. Las estructuras vasculares mediastínicas no presentan alteraciones. Cámaras cardiacas de tamaño normal. No se observa lesión ósea. No se observan linfonodos mediastínicos aumentados de tamaño.

IMPRESIÓN:
Control de pequeños nódulos pulmonares de naturaleza indeterminada en el lóbulo inferior derecho, sin cambios significativos, respecto a examen previo de Marzo de 2010.